TC de tórax

Hallazgos:
Examen técnicamente adecuado, con buena opacificación de la arteria pulmonar y sus ramas. Defectos de llene endoluminales con aspecto de “tela de araña” en arteria segmentaria basal posterior derecha. No se observan defectos de llene en el árbol arterial pulmonar compatibles con trombos agudos. Tronco de la arteria pulmonar de 31 mm de diámetro. Dilatación de arterias bronquiales. Cámaras cardiacas con relación VD/VI levemente mayor a 1. Grandes vasos mediastínicos sin alteraciones. No se observan linfonodos mediastínicos aumentados de tamaño. Superficies pleurales y pericardio sin alteraciones. Árbol traqueo-bronquial principal permeable. Engrosamiento parietal de bronquios segmentarios bilaterales. Áreas parchadas de vidrio esmerilado de predominio central, compatibles con defectos de perfusión. No se observa imágenes de condensación ni nódulos pulmonares. Esqueleto torácico con signos de espondilosis multisegmentaria. Sin lesiones óseas destructivas. En segmento hepático VIII se identifica lesión hipodensa.

Impresión:
Hallazgos compatibles con tromboembolismo pulmonar crónico. Signos de hipertensión pulmonar.